Tomografía computada de tórax
Hallazgos: Se logra adecuado contraste a nivel de arteria pulmonar y ramas segmentarias. No se observan defectos de llenado sugerentes de trombos. Arteria pulmonar a nivel de la bifurcación de calibre normal, mide 26mm.. Grandes vasos mediastínicos de trayecto y calibre normales. Calcificaciones parietales de la aorta, sin ocupación luminal. Cámaras cardiacas de tamaño normal, sin desviación de septo y con relación VD/VI menor a 1. Tubo endotraqueal bien posicionado. Árbol tráqueo-bronquial principal permeable. Extensas opacidades en vidrio esmerilado en distribución creciente a favor de gradiente gravitatorio y focos de condensación confluentes bibasales de predominio lobulo inferior derecho. Derrame pleural bilateral de predominio derecho. No se observa linfonodos mediastínicos aumentados de tamaño. Severa cifosis asociada a cambios degenerativos de la columna dorsal.
Impresión: Examen negativo para tromboembolismo pulmonar. Opacidades parenquimatosas extensas bilaterales. Derrame pleural bilateral. Ateroesclerosis aórtica. Cambios degenerativos de columna dorsal.